TC de tórax

Descripción de hallazgos:
Nódulos de hasta 5mm en segmento anterior de LSD, segmento superior de LII y segmento superior del LID, sin cambios. Engrosamiento septal bilateral, sin cambios. Engrosamiento pleural nodular irregular izquierdo sin cambios. Derrame pleural izquierdo laminar. Disminución significativa del foco de relleno alveolar periférico en LSI. No se observan los nódulos subcutáneos de la pared anterior del tórax ni las adenopatías axilares izquierdas descritas previamente. No se observa linfonodos mediastínicos aumentados de tamaño. Corazón de tamaño normal. Nódulo tiroideo heterogéneo con calcificaciones, sin cambios.

Impresión diagnóstica:
Compromiso pleural izquierdo y signos de linfangitis sin cambios significativos. Pequeños nódulos pulmonares estables. Disminución del foco de relleno alveolar en LSI.